TOMOGRAFÍA COMPUTADA DE TÓRAX

HALLAZGOS:
Vía aérea principal permeable. No se observa focos de condensación ni nódulos pulmonares sospechosos. Leve derrame pleural bilateral. Grandes vasos mediastínicos de calibre conservado. Placas de ateroma calcificadas parietales aórticas. Corazón de tamaño normal. Extensas calcificaciones en arterias coronarias. Stent en arteria coronaria DA. Leve cantidad de líquido pericárdico. Linfonodos mediastínicos de tamaño normal. Pequeños nódulos hipodensos tiroideos bilaterales. Pequeña hernia hiatal por deslizamiento. Alteración difusa del esqueleto torácico, con múltiples lesiones osteolíticas y secuelas de fracturas costales bilaterales, algunas con pequeño componente de partes blandas.. Leve cantidad de líquido peritoneal perihepático. Cálculos calcificados en el lumen vesicular. Nódulos retroperitoneales bilaterales, mayor a derecha 28 mm. Lesión masiforme en el cuerpo pancreático, de contorno lobulado, que no es posible delimitar en este estudio no contrastado.

IMPRESIÓN:
Leve derrame pleural bilateral. Compromiso osteolítico difuso y secuelas de fracturas costales bilaterales, concordante con diagnóstico de mieloma. Ateromatosis aortocoronaria. Pequeños nódulos tiroideos. Pequeña hernia hiatal. Masa pancreática y nódulos sólidos retroperitoneales, de naturaleza indeterminada. Se sugiere estudio dirigido. Colelitiasis. Leve ascitis.